TC de tórax

Hallazgos:
No se observan defectos de llene en el territorio vascular pulmonar. El tronco de la arteria pulmonar principal mide 26 mm. La relación ventrículo derecho- ventrículo izquierdo es menor de 1. Aorta de configuración y calibre normal. Linfonodos mediastínicos sin alteración. Traquea y bronquios permeables y de calibre normal. Pequeña banda atelectásica basal izquierda. No se observan focos de consolidación pulmonar.

Impresión diagnóstica:
Examen sin hallazgos de tromboembolismo pulmonar.